TC DE TÓRAX
HALLAZGOS: Se logra adecuado contraste a nivel de arteria pulmonar y ramas segmentarias. No se observan defectos de llene sugerentes de trombos. El tronco de la arteria pulmonar dilatado, mide 33 mm. Calcificas parietales aórticas y en troncos supraaórticos. Corazón de tamaño normal, calcificaciones en arterias coronarias, no se observa derrame pericárdico. Cámaras cardiacas de tamaño normal, sin desviación de septo y con relación VD/VI menor a 1. Árbol tráqueo-bronquial principal permeable. Grandes vasos mediastínicos de trayecto y calibre normal. Pulmones bien insuflados, sin imágenes de condensación ni nódulos. no hay opacidades en vidrio esmerilado. No se observa derrame pleural. No se observa linfonodos mediastínicos aumentados de tamaño. Hernia hiatal por deslizamiento.
IMPRESIÓN: Examen negativo para tromboembolismo pulmonar.